TOMOGRAFÍA COMPUTADA DE TÓRAX

DESCRIPCIÓN DE HALLAZGOS:
Árbol traqueo-bronquial principal permeable. Pulmones adecuadamente insuflados. No se observa imágenes de condensación ni nódulos sospechosos. Leve derrame pleural a derecha, de menor cuantía que en estudio previo. No se observa derrame pleural a izquierda ni derrame pericárdico. Corazón de tamaño normal. Grandes vasos mediastinicos de trayecto y calibre normal. Diámetro de la arteria pulmonar de 28 mm. No se observa linfonodos mediastínicos aumentados de tamaño. Actualmente no se visualizan los signos de congestión descritos en estudio previo. Esqueleto torácico sin lesiones infiltrativas. Secuelas de fracturas costales anteriores derechas.

IMPRESIÓN:
Leve derrame pleural derecho, de menor cuantía que estudio previo.